TC DE TÓRAX

DESCRIPCIÓN DE HALLAZGOS:
Adecuada representación de la arteria pulmonar y sus ramas primarias. Arteria pulmonar y sus ramas lobares y segmentarias permeables, sin imágenes intraluminales sugerentes de trombos. Aorta de trayecto y calibre normales. Cavidades cardíacas aumentadas de tamaño. Ateromatosis coronaria Adenopatias en region subcarinal y ventana aorto pulmonar de hasta 11 mm.. Tráquea permeable, desviada a derecha. En el hilio izquierdo se observa masa de 5 x 3 cm, con densidad de partes blandas que comprime los vasos y bronquios para los segmentos apico posteriores del lóbulo superior izquierdo asociado a atelectasia del segmento anterior. Derrame pleural bilateral de predominio izquierdo, asociado a engrosamiento nodular pleural. Nódulos pulmonares múltiples en ambos campos pulmonares de hasta 2 cms. En cortes abdominales altos, se observa lesiones hipovasculares hepáticas múltiples, nódulo suprarrenal izquierdo y formaciones de aspecto quístico renal derecho.

IMPRESIÓN:
Examen sin signos actuales de TEP hasta ramas segmentarias. Masa pulmonar apical izquierda, asociada a multiples nodulos pulmonares bilaterales, con caracteristicas de implantes secundarios. Derrame pleural bilateral de predominio izquierdo. Lesiones hipovasculares hepáticas múltiples y nódulo suprarrenal izquierdo que de estimarse necesario, se puede complementar su estudio con TC de abdomen y pelvis trifásica.